HALLAZGOS: Árbol traqueo-bronquial principal permeable. Pulmones adecuadamente insuflados, sin imágenes de condensación. El engrosamiento pleural de aspecto nodular no presenta cambios significativos al comparar con estudio anterior. Se observan algunas imágenes densas lineales de la superficie pleural que sugiere pleurodesis. El nódulo en la región basal posterior izquierda de 20 mm no presenta cambios significativos. Leve derrame pleural izquierdo, de similar cuantía respecto a estudios previos. Corazón de tamaño normal. Pericardio sin alteraciones. Grandes vasos mediastínicos de trayecto y calibre normales. No se observan linfonodos mediastínicos aumentados de tamaño. Esqueleto torácico sin lesiones infiltrativas. Secuelas de fractura en la porción proximal del húmero derecho. Pequeña hernia hiatal por deslizamiento. Bocio tiroideo, sin cambios.
IMPRESIÓN: Engrosamiento pleural y leve derrame pleural izquierdo sin variaciones. Resto del estudio sin cambios significativos.